Tomografía computada de tórax

Antecedentes:
Hepatocarcinoma. Estudio de diseminación. Se dispone de tomografía de febrero de 2019 y un examen incompleto de mayo de 2018

Descripción de hallazgos:
Tráquea y bronquios permeables. Pequeños traqueocele. No se observan focos de condensación. Cuatro nódulos pulmonares bilaterales de 4 mm y menos. Opacidad nodular de 7 mm en el lóbulo superior derecho (imagen 114). Estos nódulos estaban presentes en estudio anterior. Disminución de volumen en el lóbulo inferior izquierdo y banda atelectásica. Superficies pleurales normales. Aorta torácica y arteria pulmonar de calibre conservado. Corazón de tamaño normal. Persiste una adenopatía retrotraqueal superior derecha sin cambios. Estructura ósea sin lesiones destructivas o infiltrativas.

Impresión diagnóstica:
Pequeños nódulos pulmonares sin variaciones. Adenopatía retrotraqueal también sin cambios.